Hallazgos: Tráquea y bronquios fuentes principales permeables. Obliteración del bronquio para el lóbulo inferior izquierdo, por una masa pulmonar hiliar heterogénea, de bordes parcialmente definidos, de al menos 40 mm de diámetro, con realce heterogéneo, que se extiende al mediastino subcarinal y determina una consolidación-atelectasia del lóbulo inferior izquierdo. Esta masa contacta la cara anterior de la aorta descendente y determina disminución de calibre de las ramas de la arteria pulmonar del lóbulo inferior, aparentemente infiltra la pared del bronquio fuente ipsilateral. Se asocia a un engrosamiento nodular y realce de la pleura ipsilateral tanto parietal como mediastínica y derrame pleural leve. El engrosamiento nodular pleural se extiende al tejido adiposo extrapleural izquierdo y compromete la cúpula diafragmática izquierda, extendiéndose a la cavidad abdominal. Material hiperdenso en la pleura a izquierda, concordante con antecedente de pleurodesis. Enfisema paraseptal leve y centroacinar moderado, de predominio en lóbulos superiores y a derecha. Han aparecido extensas opacidades en vidrio esmerilado parcheadas en el pulmón derecho y aisladas en el segmento anterior del lóbulo superior izquierdo y la língula, con algunas bronquiolectasias. Engrosamiento septal liso pulmonar bilateral, significativamente menor que en examen previo. Corazón de tamaño conservado. No se identifica derrame pericárdico. Stent y calcificación de arterias coronarias. Grandes vasos mediastínicos de trayecto y calibre conservados. Ateromatosis aórtica. Numerosas adenopatías de hasta 18 mm paratraqueales inferior y superior bilaterales, paraaórticas, subcarinales, hiliares, mamarias izquierdas, paracardíacas y paraesofágicas, algunas con centro hipodenso sin cambios. Esqueleto torácico sin lesiones agresivas. Espondilosis y osteocondrosis dorsal. Varios nódulos sólidos en la superficie hepática, esplénica y en el peritoneo, visceral, de hasta 11 mm. Adenopatías retroperitoneales hasta 13 mm. Lesión focal hepática hipodensa de naturaleza indeterminada.
Impresión: Masa hiliar pulmonar izquierda y engrosamiento pleural izquierdo con extensión diafragmática, de aspecto neoplásico. Derrame pleural izquierdo leve. Disminución de los signos de congestión pulmonar. Aparición de vidrio esmerilado de predominio derecho, que puede ser de origen inflamatorio o congestivo. Resto del estudio sin cambios significativos.